TC de tórax
Hallazgos: Tráquea y bronquios principales permeables. Corazón de tamaño normal. Se observan calcificaciones en el trayecto de arterias coronarias. Arteria pulmonar y aorta de calibre conservado, se observan algunas placas calcificadas en aorta descendente. No se observan adenopatías mediastínicas ni hiliares. Pulmones bien insuflados. No se observa focos de condensación ni nódulos pulmonares. No se observa derrame pleural. En la octava costilla derecha se observa una imagen lítica, expansiva, con disrupción de la cortical, que mide aproximadamente 4.7 x 2.3 cm. Se observa lesión lítica también de contornos permeativos con leve esclerosis en el cuerpo vertebral T7.
Impresión: Lesiones líticas de aspecto agresivo en T7 y octava costilla derecha, compatibles con lesiones por mieloma. Ateromatosis cálcica de aorta y arterias coronarias.